Tomografía computada de tórax
Descripción de hallazgos: Árbol traqueo-bronquial principal permeable. Escasas opacidades finas reticulares bibasales, que desaparecen parcialmente en posición prono, que muy posiblemente estar en contexto de hipoinsuflación. Pequeños nódulos subpleurales bibasales de hasta 7 mm a derecha, de aspecto indeterminado. No se observan imágenes de condensación. No se observa derrame pleural. Pericardio sin alteraciones. Corazón de tamaño normal. Grandes vasos mediastínicos de trayecto normal. La aorta ascendente mide 42 mm de diámetro. Leve ateromatosis calcificada aórtica y supra aórtica. Engrosamiento difuso del esófago, asociado a tenues cambios inflamatorios y aumento tamaño adenopatías regionales. No se identifica neumomediastino ni colecciones. No identifico cuerpo extraño denso. No se observan linfonodos mediastínicos mayores a 10 mm. Cambios degenerativos de la columna dorsal.
Impresión: Signos de esofagitis difusa. Finas opacidades reticulares bibasales, que muy posiblemente están en contexto de hipoinsuflación. Nódulos subpleurales bibasales de aspecto indeterminado. Leve aumento de calibre de la aorta ascendente. Ateromatosis calcificada aórtica y supra aórtica.